TOMOGRAFÍA COMPUTADA DE TÓRAX

HALLAZGOS:
Árbol tráqueo-bronquial principal permeable. Persisten focos de condensación en el lóbulo inferior derecho con áreas centrales de menor densidad tras la administración de medio de contraste, sin variaciones significativas. Disminución de volumen del lóbulo inferior derecho. Moderado derrame pleural derecho, de menor cuantía que en examen previo, con contornos convexos y leve realce de la pleura parietal. No se observa derrame pleural a izquierda. Grandes vasos mediastínicos de trayecto y calibre normales, con algunas placas de ateroma parietales aórticas. Corazón de tamaño normal. No se observa linfonodos mediastínicos aumentados de tamaño. Nódulos hipodensos tiroideos de hasta 8 mm.

IMPRESIÓN DIAGNÓSTICA:
Focos de condensación en lóbulo inferior derecho, sin variaciones significativas. Derrame pleural derecho complicado, de menor cuantía respecto a estudio previo. Ateromatosis cálcica aórtica. Nódulos tiroideos.